Tomografía computada de tórax

Hallazgos:
La masa de adenopatías mediastínicas anterior presenta disminución de tamaño en comparación a examen previo. El conglomerado mayor medía 3 x 1.2 cm. actualmente mide 2,5 x 1,0 cm . aprox. , linfonodo mediastínico paratraqueal derecho inferior, no presenta cambios, mide 0,9 cm. Se identifica aumento difuso de tamaño del timo , sin constituir una masa, su espesor alcanza 12 mm. Disminución de tamaño de las adenopatías axilares. Pequeños nódulos calcificados de 3 mm. en los segmentos apical del lóbulo superior derecho y en segmento basal lateral del lóbulo inferior izquierdo. Árbol tráqueo-bronquial principal permeable. Grandes vasos mediastínicos de trayecto y calibre normal. Pulmones bien insuflados. No se observa derrame pleural. Corazón de tamaño normal.

Impresión diagnóstica:
Disminución de tamaño de adenopatías mediastínicas. Aumento de tamaño del timo.